Descripción de hallazgos:
Árbol traqueo-bronquial principal permeable. Engrosamiento difuso de las paredes bronquiales. Pulmones sin imágenes de condensación. Pequeños nódulos menores a 2 mm en el segmento anterior del LSD (imagen 89/317) y ápico-posterior del LSI (imagen 78/317), de carácter inespecífico. Atelectasia parcial del lóbulo medio, especialmente del segmento lateral, con algunos signos de ocupación bronquial por secreciones. Bandas atelectásicas en LID, língula y LII. Superficies pleurales y pericardio sin alteraciones. Corazón de tamaño aumentado por crecimiento de la aurícula izquierda. Grandes vasos mediastínicos de trayecto y calibre normales. Placas de ateromas calcificadas en aorta y arterias coronarias. No se observan linfonodos mediastínicos aumentados de tamaño. Linfonodo calcificado subcarinal. Esqueleto torácico sin lesiones traumáticas ni infiltrativas evidentes. Leve disminución de altura del cuerpo vertebral T5. Calcificación cortical renal izquierda.

Impresión:
Atelectasia parcial del lóbulo medio. Ateromatosis cálcica aorto-coronaria. Cardiomegalia.